TC DE TÓRAX

HALLAZGOS:
En el mediastino posterior se observa una masa de 21 x 16,8 x 12,5 cm. que se extiende desde la región de la carina hasta el espacio retrocrural. Esta masa tiene contornos bien definidos y estructura heterogénea. Desplaza las estructuras adyacentes, específicamente el corazón, los grandes vasos, bronquios y el esófago. El esófago es observa dilatado en la región superior y con contenido líquido. No se observa evidente invasión de estructuras vecinas ni de la pared torácica. Con uso de contraste endovenoso la lesión se observa heterogénea con áreas de baja densidad que pueden corresponder a necrosis. Atelectasia pasiva de lóbulo medio y lóbulo inferior derecho. Leve derrame pleural derecho. Bandas atelectásicas en el pulmón izquierdo. Pequeño nódulo de 3 mm. en segmento antero medial del lóbulo inferior izquierdo. Corazón de tamaño normal. Compresión de las aurículas por la masa previamente descrita. No se observan adenopatías mediastínicas. Linfonodos cervicales levemente prominentes, no mayores de 10 mm. de diámetro menor.

IMPRESIÓN:
Masa mediastínica posterior de aspecto neoplásico. Indispensable estudio histológico. Leve derrame pleural derecho. Pequeño nódulo pulmonar izquierdo de naturaleza indeterminada.